Informe de TC de tórax
Descripción de hallazgos: Tráquea y bronquios principales permeables. Masa pulmonar del lóbulo superior derecho, espiculada, de 30. 7 mm de diámetro, múltiples nódulos pulmonares espiculados, los de mayor tamaño en el lóbulo medio de 11 mm (imagen 249) y lóbulo inferior izquierdo de 11 mm (imagen 207). Derrame pleural izquierdo de leve cuantía. Adenopatía supra aórtica izquierda de 23 mm. Corazón y vasos del mediastino de calibre y trayecto normal, moderada calcificación de aorta torácica. Numerosas lesiones óseas tanto líticas como escleróticas, y con componente de partes blandas, que comprometen todo el esqueleto visible, destaca una lesión infiltrativa en la columna dorsal alta, con componente de partes blandas intrarraquídeo. Hernia hiatal por deslizamiento que contiene parte del fundus gástrico. Como variante anatómica se ve un nódulo de la vena ácigos.
Impresión: Neoplasia broncogénica lóbulo superior derecho con numerosos implantes esqueléticos, inclusive dorsal alto con componente intrarraquídeo, adenopatías mediastínicas, derrame pleural izquierdo, y nódulos pulmonares bilaterales compatibles con implantes. Ateromatosis aórtica.